Antecedentes: Cáncer gástrico operado en control. Se compara con estudios previos ultimo TC de 13-12-2018.
Hallazgos: Vía aérea principal permeable, tráquea con morfología en vaina de sable. Pulmones adecuadamente insuflados. No se observan condensaciones ni nódulos pulmonares mayores a 4 mm de diámetro. Granuloma calcificado basal izquierdo y opacidad nodular adyacentes sin variaciones. Moderados enfisema centrolobulillar bilateral, sin cambios. Linfonodos intra-cisurales pequeños bilaterales, benignos. Retículo subpleural basal bilateral de predominio derecho sin variaciones No se observan signos de fibrosis. Superficies pleurales normales. Corazón de tamaño normal. Grandes vasos mediastínicos permeables y de calibre normales, aorta elongada. Ateromatosis calcificada de aorta y arterias coronarias. Linfonodos de 10mm paraaórticos, sin cambio respecto a estudio previo. Catéter venoso central con extremo distal en vena cava inferior. Hernia hiatal por deslizamiento. Estructura ósea sin lesiones destructivas o infiltrativas.
Impresión diagnóstica: Examen sin hallazgos sugerentes de diseminación en el tórax.